Informe de TC de tórax

Hallazgos:
Tráquea y bronquios principales permables. En el parénquima pulmonar persisten los nódulos pequeños visualizados en examen previo que no presentan cambios en su morfología ni tamaño. No miden más de 4 mm. No han aparecido otros nódulos. No se observan focos de condensación ni signos de compromiso intersticial. Secuelas de radioterapia en las regiones mediales de ambos pulmones. En el mediastino los grandes presentan configuración y calibre normal. No se observan linfonodos mediastínicos aumentados de tamaño.

Impresión:
Pequeños nódulos pulmonares, sin cambios al comparar con estudio previo.